Informe de TC de tórax
Hallazgos: Examen limitado por artefacto de movimiento y respiración de la paciente Árbol traqueo-bronquial principal permeable. Pulmones sin imágenes de condensación ni nódulos mayores de 4 mm Superficies pleurales y pericardio sin alteraciones. Corazón de tamaño normal. Ateromatosis cálcica arterias coronarias. Tronco de la arteria pulmonar, mide 27 mm, se identifica la rama principal derecho con dilatación hasta 24 mm .No se observan defectos de llene en tronco ni ramas de la arteria pulmonar. Grandes vasos mediastínicos de trayecto y calibre normales. Placas de ateroma No se observan linfonodos mediastínicos aumentados de tamaño. Esqueleto torácico sin lesiones traumáticas ni infiltrativas evidentes. Cambios degenerativos en columna dorsal.
Impresión: Ateromatosis aorta y coronaria.